Informe de TC de tórax
Antecedentes clínicos: Linfoma, adenopatías inguinales. No se cuenta con exámenes previos.
Descripción de hallazgos: Vía aérea principal permeable. No se observa focos de condensación. Opacidad pulmonar focal espiculada, con broncograma aéreo, de aproximadamente 25 x 25 mm, ubicada en el segmento basal posterior del lóbulo inferior derecho. Pequeños nódulos pulmonares de hasta 5 mm bilaterales (imágenes 104, 143, 218 y 240). Bandas atelectásicas en língula y lóbulo medio. No se observa nódulos pleurales ni derrame. Grandes vasos mediastínicos permeables y de calibre conservado. Ateromatosis cálcica de la aorta y troncos supraaórticos. Corazón de tamaño conservado, no se observa derrame pericárdico. No se observa adenopatías hiliares y mediastínicas. Muy pequeña hernia hiatal por deslizamiento. No se observa lesiones óseas de carácter agresivo. Acentuados cambios degenerativos en columna dorsal y lumbar y en articulación glenohumeral derecha.
Impresión: Opacidad focal pulmonar basal derecha sospechosa de lesión neoplásica. Pequeños nódulos pulmonares bilaterales de naturaleza indeterminada. Ateromatosis aórtica. Hernia hiatal.